Informe de TC de tórax
Hallazgos: Examen técnicamente adecuado, con buena opacificación de la arteria pulmonar y sus ramas. Dilatación y defectos de llene centrales en ramas segmentarias de todos los lóbulos pulmonares, con mayor compromiso del lóbulo inferior derecho. Tronco de la arteria pulmonar calibre normal, mide de 29 mm de diámetro. Corazón de tamaño conservado, relación VD/VI menor a 1. Adenopatías subcarinales de hasta 20 mm. Algunos linfonodos paraaórticos levemente aumentados de tamaño hasta 9 mm. Pequeña adenopatía paracardíaca derecha de 6 mm Superficies pleurales y pericardio sin alteraciones. Derrame pleural moderado bilateral. Árbol traqueo-bronquial principal permeable. Múltiples imágenes de relleno alveolar y vidrio esmerilado con predominio en LSD , de distribución parcheada, de predominio peribroncovascular, aunque hay algunas opacidades en vidrio esmerilado periféricas de base pleural. Atelectasias parciales de los lóbulos inferiores. Esqueleto torácico sin lesiones. Reservorio de quimioterapia en hemitórax anterior izquierdo, con extremo distal de catéter en vena cava superior. Catéter yugular derecho con extremo distal también en vena cava superior.
Impresión diagnóstica: Tromboembolismo pulmonar bilateral de aspecto agudo, segmentario, sin signos de sobrecarga ventricular derecha. Moderado derrame pleural bilateral. Condensaciones y vidrio esmerilado en lóbulos superiores, podrían estar en contexto de distress respiratorio. Algunos focos periféricos pueden corresponder a infarto - hemorragia pulmonar. Adenopatías subcarinal y paracardíaca derecha.